HALLAZGOS:
Aorta torácica de calibre normal, permeable, sin imágenes parietales hiperdensas ni flap de disección. Presenta algunas placas de ateroma parietales parcialmente calcificadas. Orígenes de los troncos supraaórticos, tronco celíaco, arterias mesentéricas superior e inferior y arterias renales permeables y de calibre normal, con algunas placas ateromatosas. Tronco arterial pulmonar de calibre normal. Defectos de llene centrales y dilatación de la arteria pulmonar del segmento anterior del lóbulo superior izquierdo y de ramas subsegmentarias lateral del lóbulo medio, basal lateral del lóbulo inferior derecho y basal anteromedial del lóbulo inferior izquierdo, compatibles con trombos. Corazón de tamaño normal. No se observa derrame pericárdico. Dilatación de arterias bronquiales hasta 4 mm. No se observa derrame pleural. Vía aérea principal permeable. No se observa focos de condensación ni nódulos pulmonares sospechosos. Quiste pulmonar de 10 mm en el lóbulo inferior izquierdo, inespecífico. Esqueleto torácico sin lesiones destructivas.

IMPRESIÓN:
Sin evidencias de síndrome aórtico. Tromboembolismo pulmonar bilateral de aspecto agudo, sin signos de sobrecarga ventricular derecha. Dilatación de arterias bronquiales.